TC de tórax
Descripción de hallazgos: Arbol traqueobronquial principal permeable. Pequeño nódulo de 3 mm ubicado en el lóbulo medio. No se identifica masas pulmonares, neumotórax ni derrame pleural. Corazón de tamaño normal. No se observa derrame pericárdico. Prótesis valvular aórtica con prótesis proximal en aorta ascendente y la raíz aórtica. Electrodo epicárdico. Cerclajes esternales, algunos fracturados pero no desplazados Aorta de trayecto y calibre habitual. No identifico linfonodos mediastínicos aumentados de tamaño. Colelitiasis.
Impresión diagnóstica: Pequeño nódulo pulmonar derecho de naturaleza indeterminada. Válvula protésica aórtica con extensión proximal en la aorta ascendente. Colelitiasis.